Tomografía computada de tórax

Descripción de hallazgos:
Árbol traqueo-bronquial principal permeable. Bronquiectasias varicosas que comprometen los segmentos basales derechos principalmente el posterior y lateral. Extensos focos de condensación bilaterales con imágenes en vidrio esmerilado asociado que comprometen los segmentos basales posterior, lateral y medial del lóbulo inferior derecho, y los segmentos ápico posterior y lingular inferior del lóbulo superior izquierdo. Extensas atelectasias subsegmentarias que comprometen los segmentos basales del lóbulo inferior izquierdo. Superficies pleurales y pericardio sin alteraciones. Corazón de tamaño aumentado. Ateromatosis cálcica coronaria. Grandes vasos mediastínicos de trayecto y calibre normales. Aorta elongada con calcificaciones parietales que no determina estenosis significativa. No se observan linfonodos mediastínicos aumentados de tamaño. Prominente cifosis dorsal. Marcados cambios degenerativos de la columna dorsal. Aplastamiento vertebral del cuerpo vertebral de D4 de aspecto secuelar.

Impresión diagnóstica:
Focos de condensación asociados a vidrio esmerilado bilaterales, de aspecto inflamatorio infeccioso. Extensas atelectasias subsegmentarias de los segmentos basales del lóbulo inferior izquierdo. Bronquiectasias varicosas de los segmentos basales del lóbulo inferior derecho. Ateromatosis cálcica aórtica y coronaria. Prominentes cifosis dorsal.